TC DE TÓRAX
HALLAZGOS: Vía aérea principal permeable. Tenue opacidad en vidrio esmerilado periférica en los segmentos basales del lóbulo inferior derecho, que ya estaba presente en examen previo. No se observa focos de condensación ni nódulos pulmonares. Tampoco derrame pleural. Grandes vasos mediastínicos permeables. Reservorio de quimioterapia con extremo de catéter en vena cava superior. Calcificaciones parietales aórticas y en los troncos supraaórticos. Corazón aumentado de tamaño, principalmente por dilatación de las cámaras izquierdas. Pequeño foco de adelgazamiento de la pared lateral del tercio medio del VI con hipodensidad subendocárdica. Calcificaciones en arterias coronarias. No se observaron adenopatías. Sin lesiones óseas de carácter infiltrativo.
IMPRESIÓN: Sin evidencias de diseminación torácica. Dilatación de cavidades cardíacas izquierdas y secuela de infarto de la pared lateral del VI. Ateromatosis aortocoronaria.